Tomografía computada de tórax
Hallazgos: Árbol tráqueo-bronquial principal permeable. Campos pulmonares sin imágenes de condensación. Nódulo de 3 mm en LID (imagen 93). Pequeñas imágenes de impactación mucosa bronquial. Grandes vasos mediastínicos de trayecto y calibre normal. Superficies pleurales y pericardio sin alteraciones. No se observa derrame pleural. No se identifican linfonodos mediastínicos aumentados de tamaño. Corazón de tamaño normal. Esqueleto torácico sin evidencias de lesiones traumáticas ni destructivas. Nódulo tiroideo izquierdo hipodenso de 5 mm.
Impresión diagnóstica: Nódulo pulmonar subcentimetrico de naturaleza indeterminada. Nódulo tiroideo izquierdo, que podría ser caracterizado con ecografía.